TC de tórax
Descripción de hallazgos: Vía aérea principal permeable. Cambios quirúrgicos en el pulmón derecho. Sin variaciones el engrosamiento septal periférico del lóbulo inferior derecho. El nódulo sólido del segmento basal posterior del lóbulo inferior derecho mide 11 mm (volumen 0,542 ml) y en examen previo medía 9 mm (0.386 mL). Otro nódulo del segmento apicoposterior de lóbulo superior izquierdo aumentó de 3 a 5 mm (imagen 98). No ha aparecido derrame pleural. Se ha hecho evidente un nódulo de 2 mm en el segmento basal anteromedial del lóbulo inferior izquierdo (157). Varios otros nodulillos bilaterales menores de 3 mm. Reservorio de quimioterapia sin cambios de posición. Calibre filiforme de la vena braquiocefálica derecha y de parte de la vena cava superior, posiblemente secuela de trombosis. Restantes vasos del mediastino calibre normal. Corazón de tamaño normal, no se observa derrame pericárdico. Tampoco adenopatías. Sin lesiones óseas de carácter agresivo. Foco esclerótico en el cuerpo esternal, sin cambios. Acentuada disminución difusa de la densidad hepática.
Impresión: Aumento de tamaño de los nódulos pulmonares que se controlan. Esteatosis hepática difusa.